TC de tórax

Hallazgos:
Árbol traqueo-bronquial principal permeable. Tubo endotraqueal bien situado. Múltiples focos de condensación y áreas de densidad en vidrio esmerilado bilaterales. Atelectasias subsegmentarias en los lóbulos inferiores. Leve derrame pleural bilateral, mayor a derecha. Corazón de tamaño normal. No se observa derrame pericárdico. Grandes vasos mediastínicos de trayecto y calibre normales. Leve ateromatosis cálcica aórtica. Catéter venoso central yugular derecho con su extremo en vena cava superior. No se observan linfonodos mediastínicos aumentados de tamaño. Sonda enteral avanzada hasta el estómago. Leve cantidad de líquido libre peritoneal perihepático. Acuñamiento anterior del cuerpo vertebral T8. Secuelas de fracturas consolidadas en arcos costales posteriores izquierdos.

Impresión diagnóstica:
Múltiples focos de condensación y áreas de densidad en vidrio esmerilado bilaterales, que pueden presentarse en el contexto de patología infecciosa o distres. Leve derrame pleural bilateral. Acuñamiento anterior del cuerpo vertebral T8.